Hallazgos:
Engrosamiento bronquial en el LSD. Existe un nódulo hiliar derecho, de 29 x 13 mm, en relación al origen del bronquio para el segmento anterior del lóbulo superior derecho. Esto se asocia a engrosamiento septal interlobulillar en el LSD con una pequeña condensación en este mismo segmento y disminución de volumen con desviación del mediastino hacia el lado ipsilateral. Enfisema centrolobulillar bilateral con una bulla de 10 mm en el segmento lateral del lóbulo superior derecho. Nódulo calcificado de 4 mm en el segmento anterior del lóbulo superior derecho. Dos nódulos en vidrio esmerilado, ambos de 5 mm, ubicados en el segmento basal lateral del lóbulo inferior derecho. También en el segmento basal lateral hay unos pequeños nódulos subpleurales de hasta 3 mm. Nódulo calcificado de 7 mm adyacente a la cisura mayor izquierda. Derrame pleural derecho leve. Placas parietales calcificadas en arco aórtico. Tronco de la arteria pulmonar mide 36 mm. Corazón de tamaño normal. Pericardio normal Adenopatía pretraqueal de 10 mm en su eje menor. Engrosamiento nodular de la pleura en relación al lóbulo superior derecho y de la cisura mayor. En cortes abdominales superiores se observa nódulos suprarrenales bilaterales de hasta 31 UH sin contraste.

Impresión:
1. Nódulo hiliar derecho con signos de linfangitis carcinomatosa y compromiso pleural neoplásico. 2. Dos nódulos en vidrio esmerilado del segmento basal lateral del lóbulo inferior derecho. 3. Enfisema pulmonar.. 4. Signos de hipertensión pulmonar. 5. Ateromatosis cálcica aórtica. 6. Nódulos suprarrenales bilaterales de naturaleza indeterminada.